INFORME DE TC DE TÓRAX

DESCRIPCIÓN DE HALLAZGOS:
Árbol tráqueo-bronquial principal permeable con escasas secreciones traqueales. Grandes vasos mediastínicos de trayecto y calibre normal. Leve elongación de la aorta descendente. Dilatación de arteria bronquial derecha. Calcificación parietal a nivel del istmo aórtico. Pulmones bien insuflados, sin sombras de condensación. Nódulo subpleural densamente calcificado de 4 mm en el lóbulo posterior de LII No se observa derrame pleural. En el mediastino anterior se observa un nodulo ovalado de baja atenuacion, mide 13 mm en su diámetro menor. Corazón con aumento de tamaño de cavidades derechas. Colelitiasis. Calcificación parietal de la arteria esplénica a nivel del hilio.

IMPRESIÓN:
Nódulo calcificado del LII. Nódulo mediastínico anterior, puede corresponder a timoma. Colelitiasis. Dilatación de arteria bronquial derecha.